Informe de TC de tórax

Hallazgos:
Árbol traqueobronquial principal permeable. Escasas secreciones en tráquea media. Engrosamiento bronquial difuso. Leve enfisema centrolobulillar y paraseptal de predominio en lóbulos superiores. Bula de 18 mm en la cisura menor. Tenues nódulos centrolobulillares en lóbulos superiores de predominio periférico. Pequeño nódulo de 2 mm en segmento basal lateral del lóbulo inferior izquierdo (imagen 243). No se observa nódulos pulmonares sospechosos. Atelectasias parciales en lóbulo medio y língula. Superficies pleurales y pericardio sin alteraciones. Corazón de tamaño normal. Calcificaciones coronarias. Grandes vasos mediastínicos de calibre y trayecto normales. Ateromatosis cálcica aórtica y de vasos supraaórticos. No se observa linfonodos mediastínicos aumentados de tamaño. Secuelas de fracturas en los arcos anteriores de la segunda, tercera y desde la quinta a la séptima costillas derechas.

Impresión:
Enfisema pulmonar leve. Escasos nódulos centrolobulillares que puede reflejar bronquiolitis respiratoria. Atelectasias en lóbulo medio y língula. Ateromatosis aorto-coronaria y de vasos supraaórticos.